Hallazgos: Árbol traqueo-bronquial principal permeable. Banda parenquimatosa densa en el lóbulo inferior izquierdo. Nódulos calcificados de 6 y 2 mm en el segmento anteromedial del lóbulo inferior izquierdo, benignos. Pulmones sin imágenes de condensación. Superficies pleurales y pericardio sin alteraciones. Corazón de tamaño normal. Grandes vasos mediastínicos de trayecto y calibre normales. No se observan linfonodos mediastínicos aumentados de tamaño. Presencia de tejido tímico en mediastino anterior, sin nódulos. Leve prominencia del conducto torácico. Nódulo hipodenso tiroideo izquierdo de 6 mm. Esqueleto torácico sin lesiones traumáticas ni infiltrativas evidentes. Calcificaciones de 2 mm en ambos senos renales, sin dilatación pielocalicial.
Impresión: Pequeño nódulo tiroideo izquierdo. Nefrolitiasis bilateral no obstructiva. Resto del examen sin hallazgos significativos.